DESCRIPCIÓN DE HALLAZGOS: Traquea y bronquios principales permeables. Parénquimas pulmonares de volumen y arquitectura normal. En el lóbulo inferior izquierdo se observa un nódulo subpleural de 4 mm. En el lóbulo inferior derecho se observa un nódulo de 3 mm. No observo derrame pleural ni pericárdico. En el mediastino anterior, se observa un nódulo ovalado, bien delimitado de 15 mm, sin calcificaciones ni densidades adiposas en su interior. No se observa adenopatías mediastínicas. Como variante de la ramificación del arco aórtico en la arteria vertebral izquierda nace directamente desde este. No observo lesiones óseas sospechosas. Mínimo enfisema pulmonar.
IMPRESIÓN: Lesión mediastínica sugerente de un timoma. Diminutos nódulos pulmonares de aspecto indeterminado, se sugiere controlar. Mínimo enfisema.